Hallazgos: Estudio técnicamente limitado por movimientos respiratorios de la paciente e hipoinsuflación. Árbol tráqueo-bronquial principal permeable. Opacidades en vidrio esmerilado más prominentes en bases y atelectasias subsegmentarias en lóbulos inferiores, posiblemente en contexto de hipoinsuflación. Nódulo pulmonar sólido de 7 mm en el lóbulo medio (imagen 62). No se identifican imágenes de condensación. No se observa derrame pleural. Linonodo hiliar derecho aumentado de tamaño, mide 11 mm en su eje menor. No se observa linfonodos mediastínicos aumentados de tamaño. Corazón de tamaño normal. Grandes vasos mediastínicos de trayecto y calibre normal. Tiroides aumentada de tamaño con diámetro anteroposterior de 25 mm en el lóbulo derecho, en el cual se identifica una imagen nodular de 10 mm.
Impresión: Examen técnicamente limitado por condiciones descritas. Nódulo sólido del lóbulo medio. Se sugiere control en 6 a 8 semanas. Adenopatía hiliar derecha. Bocio nodular.